TC de tórax
Hallazgos: Vía aérea central permeable. Engrosamiento de las paredes bronquiales. Tapones mucosos periféricos. No se observa focos de condensación ni nódulos sospechosos. Nódulo calcificado de 8 mm en segmento superior del LID. Otros pequeños nódulos calcificados benignos. Moderado enfisema centrolobulillar. Bandas atelectásicas bibasales y en língula. Placas cálcica pleural en receso costofrénico derecho y otro más pequeña anterior. Derrame pleural laminar izquierdo. Corazón de tamaño normal. Calcificaciones coronarias y en región sinusal aórtica. No se observa derrame pericárdico. Dilatación leve de la aorta ascendente hasta 36 mm. Tronco de la arteria pulmonar de calibre conservado. Placas cálcicas en pared aórtica y emergencia de troncos supraórticos. Origen común de tronco braquicefálico derecho y ACC izquierda como variante. No se observa linfonodos mediastínicos mayor de 10 mm. Pequeñas calcificadas. Signos de nefropatía crónica. Aerobilia. Divertículo duodenal. No se observa lesiones óseas agresivas. Fracturas compresivas con acuñamiento de cuerpos vertebrales torácicos medios, bajos y lumbares superiores. Secuelas de fracturas costales bilaterales.
Impresión: Sin evidencia de neumonía ni hemorragia alveolar. Moderado enfisema pulmonar. Placas pleurales calcificadas y nódulos calcificados sugerentes de enfermedad pleuropulmonar asociada al asbesto. Leve dilatación de la aorta ascendente. Ateromatosis aortocoronaria y de troncos supraaórticos. Aerobilia. Divertículo duodenal. Signos de nefropatía crónica. Fracturas por insuficiencia de cuerpos vetebrales tóraco-lumbares.